Hallazgos:
Árbol tráqueo-bronquial principal permeable, se observa en lumen de traquea supracarinal imagen densa probablemente secundarias secreciones endoluminales. Destaca deformación en la pared de bronquio principal, lobar superior y segmentarios de LSD secundario a atelectasia y bandas fibróticas apicales, asociadas a bronquiectasias por tracción. También se observa dilatación bronquial cilíndrica en el lóbulo medio. Grandes vasos mediastínicos de trayecto y calibre normal. Aorta ascendente de 28 mm, descendente 23 mm, tronco arteria pulmonar de 22 mm de diámetro. Pulmones sin imágenes de condensación. Pequeños granulomas calcificados. Nódulo sólido en el segmento apicoposterior de 4.7mm. Nódulo de 4 mm en el segmento basal anterior del LID. No se observa derrame pleural. No se observa linfonodos mediastínicos aumentados de tamaño. Corazón de tamaño normal.

Impresión:
Atelectasia cicatricial parcial e imágenes fibróticas residuales apicales en el LSD. Bronquiectasias en el LSD y lóbulo medio. Pequeños nódulos pulmonares de naturaleza indeterminada.